HALLAZGOS: Arteria pulmonar permeable, mide 30mm de diámetro, adecuadamente contrastada. Previo a la bifurcación de los segmentos basales posterior y lateral se observa una pequeña imagen hipodensa, lineal, fina, que pudiese corresponder a trombo segmentario. Aorta de calibre normal, con algunas placas de ateroma calcificadas en su pared. Corazón de tamaño normal, con relación VD/VI menor de 1. No se observa linfonodos mediastínicos aumentados de tamaño. Árbol tráqueo-bronquial principal permeable. Pulmones bien insuflados, no se observan focos de condensación. Pequeños nódulos de 4 mm , dos en lóbulo medio y uno en segmento anterior del lóbulo superior derecho. Nódulo calcico de 5mm en el segmento superior del lóbulo inferior derecho. No se observa derrame pleural. En cortes abdominales se observa disminución del tamaño del hígado, que presenta contornos nodulares, con aumento relativo de tamaño del lóbulo caudado e izquierdo, asociado a ascitis.
IMPRESIÓN: Imagen sugerente de tromboembolismo segmentaria en arteria para segmento basal posterior derecha, por la morfologia del defecto de llene, podria ser antiguo. Aumento de diámetro de la arteria pulmonar, podria ser signo de hipertensión pulmonar. Nódulos pulmonares derechos de naturaleza indeterminada. Ateromatosis calcica aortica. Signos de daño hepático crónico y ascitis.